HALLAZGOS:
Tráquea y bronquios permeables. Leve engrosamiento bronquial bilateral. Tenue enfisema centrolobulillar en las regiones superiores. No se observan focos de condensación. Opacidad con atenuación en vidrio esmerilado en el lóbulo superior izquierdo de 20 mm de diámetro aproximadamente. Tenues opacidades nodulares en vidrio esmerilado centrolobulillares en las regiones superiores. Superficies pleurales sin engrosamientos o derrame. Aorta y arteria pulmonar de calibre conservado. Corazón de tamaño normal. No se observan adenopatías mediastínicas o hiliares. Tenue imagen nodular en el lóbulo tiroideo derecho de 15 mm. Estructura ósea sin lesiones destructivas o infiltrativas. Adenoma suprarrenal izquierdo. Quiste renal izquierdo. Engrosamiento parietal gástrico de hasta 30 mm como hallazgo incidental.

IMPRESIÓN:
Leve enfisema pulmonar. Signos de bronquiolitis respiratoria. Opacidad con atenuación en vidrio esmerilado en el lóbulo superior izquierdo que se sugiere controlar. Posible nódulo tiroideo. Engrosamiento parietal gástrico sospechoso de una lesión proliferativa, que se sugiere evaluar en forma dirigida.